Descripción de hallazgos: En relación a examen previo se observa aparición de pequeño defecto de llene en rama segmentaria del lóbulo inferior derecho compatible con trombo. Tronco de la arteria pulmonar de calibre normal. No se observa dilatación del VD. Pequeño foco de condensación lobulillar en el segmento superior lóbulo superior derecho y segmentos basales del lóbulo inferior derecho. El derrame pleural laminar izquierdo no presenta cambios. Las numerosas lesiones óseas no presentan cambios.
Impresión: Tromboembolía pulmonar segmentaria, sin signos de sobrecarga del VD. Pequeños focos lobulillares en el pulmón derecho, posiblemente de origen inflamatorio infeccioso.